Descripción de hallazgos: Vía aérea principal permeable. No se observa focos de condensación ni nódulos pulmonares mayores de 5 mm. Pequeño nódulo paracisural izquierdo de 3 mm, con aspecto de linfonodo intrapulmonar. Superficie pleural lisa, sin derrame. Grandes vasos mediastínicos permeables y de calibre normal. Corazón de tamaño normal, sin derrame pericárdico. No se observa linfonodos mediastínicos, hiliares o axilares mayores de 10 mm. Nódulo subcutáneo de baja densidad en la región pectoral superior derecha de 9 mm, puede corresponder a pequeño foco de necrosis grasa. Esqueleto torácico sin lesiones destructivas. El plano adiposo subcutáneo de la pared torácica lateral superior izquierda se observa una lesión con densidad de tejido adiposo, bien delimitada, aparentemente con una fina cápsula, que mide aproximadamente 10 x 6 cm en su eje mayor en el plano axial. No se observa alteraciones de los planos blandos más profundos. Lesiones focales hepáticas vascularizadas (al menos 6), la mayor de 39 mm en el segmento VII y otra lesión hipodensa de 10 mm en el segmento V. Nódulo suprarrenal izquierdo de baja densidad (menor a 10 UH), de 15 mm, con caracteres de adenoma. Quistes renales derechos.
Impresión: Nódulo de estirpe lipomatosa en la pared torácica izquierda, según lo descrito. Lesiones focales hepáticas de naturaleza indeterminada.